Tomografía computada de tórax
Hallazgos: Tráquea y bronquios principales permeables y de calibre conservado. Pequeño traqueocele derecho. Leve a moderado derrame pleural derecho asociado a condensación y disminución de volumen en el lóbulo inferior. Leve condensación subpleural basal posterior izquierda. No se observan nódulos pulmonares. Grandes vasos de configuración y calibre conservado. Ateromatosis aórtica. Corazón de tamaño normal. No se observan linfonodos hiliares o mediastínicos aumentados de tamaño.
Impresión: Moderado derrame pleural derecho y condensación en el lóbulo inferior derecho. Leve condensación subpleural basal izquierda. Ateromatosis aórtica.